TC de tórax

Hallazgos:
Traquea y bronquios principales de configuración normal. Se identifican pequeñas bronquiectasias en ambas bases, asociado a micronódulos algunos de ellos calcificados, impactados en la vía aérea pequeña subpleural. No se identifican masas pulmonares ni zonas de condensación. No hay evidencias de derrame pleural ni neumotórax. Aorta torácica elongada, con 3.6 cm de diámetro en la aorta ascendente y con múltiples calcificaciones parietales. Arteria pulmonar y troncos arteriales supra aórticos de configuración normal. Corazón aumentado de tamaño con calcificaciones destacadas especialmente en las regiones proximales de las arterias coronarias. Calcificaciones en la válvula aórtica. Leve engrosamiento pericárdico. No hay adenopatías hiliares ni mediastínicas.

Impresión diagnóstica:
Leves bronquiectasias bilaterales Ateromatosis cálcica de aorta torácica. Ateromatosis coronaria.